Informe de TC de tórax

Hallazgos:
Examen limitado por artefacto de movimiento respiratorio e hipoinsuflación pulmonar. Pulmones hipoinsuflados, con marcado ascenso del diafragma, de mayor magnitud a izquierda. Tráquea permeable. Disminución de calibre del bronquio fuente derecho, sin cambios. Hernia hiatal con ascenso de fondo y antro gástrico y asas de colon transverso, con desplazamiento anterior del mediastino Dilatación y presencia de contenido líquido del esófago torácico. No se identifica focos de condensación. Atelectasias subsegmentarias del LID y casi completa del LII, persistiendo su segmento superior insuflado. Leve enfisema pulmonar paraseptal, sin cambios. Leve derrame pleural izquierdo. Grandes vasos mediastínicos de calibre normal. Ateromatosis calcificada aórtica y de vasos supraaórticos. Corazón de tamaño normal. No se observa adenopatías. Deformidad de la caja torácica determinado por acentuada incurvación escoliótica en columna dorsolumbar de convexidad izquierda. Aplanamiento y acuñamiento anterior de los cuerpos vertebrales T7 y T10, compatible con fractura por insuficiencia, sin variaciones significativas.

Impresión:
Acentuado ascenso diafragmático. Menor calibre del bronquio fuente derecho, de posible origen compresivo. Gran hernia hiatal y dilatación esofágica. Enfisema pulmonar. Leve derrame pleural izquierdo. Ateromatosis aórtica y de vasos supraaórticos. Fracturas por insuficiencia vertebrales dorsales.